Hallazgos:
Árbol traqueo-bronquial principal permeable. Quiste pulmonar de 22 mm en lóbulo superior izquierdo. No se observa focos de condensación ni nódulos mayores de 5 mm. Atelectasia parcial del lóbulo inferior derecho, asociado a ascenso del hemidiafragma ipsilateral. Defectos de llenado centrales ubicados en la arteria pulmonar derecha y las ramas segmentarias del apical superior derecho, lóbulo medio y basal posterior derecho. También existe un defecto de llenado central ovalado de 15 mm en la vena cava superior. Finalmente, un pequeño defecto de llene en la vena yugular interna izquierda. Corazón tamaño normal, con mayor tamaño de las cámaras derecha respecto a izquierda y rectificación de septo interventricular. Estos hallazgos se asocian a moderado derrame pericárdico. Grandes vasos mediastínicos de trayecto y calibre conservados. No se observan adenopatías hiliares ni mediastínicas. Tiroides normosituada, de tamaño normal, con algunos pequeños nódulos hipodensos bilaterales de hasta 4 mm. Nódulo calcificado tiroideo izquierdo de 6 mm. Esqueleto torácico sin evidencia lesión traumática ni destructiva.

Impresión:
Tromboembolismo pulmonar agudo en arteria pulmonar y ramas segmentarias apical superior y basal posterior derechas, y en lóbulo medio, con signos de sobrecarga derecha. Trombosis en vena cava superior y en vena yugular interna izquierda, de aspecto reciente. Atelectasia parcial del lóbulo inferior derecho. Nódulos tiroideos hipodensos derechos y nódulo calcificado izquierdo, que se sugiere estudiar en forma diferida con ultrasonido. Quiste pulmonar izquierdo.